Tomografía computada de tórax

Hallazgos:
Árbol tráqueo-bronquial principal permeable. La aorta ascendente mide 42 mm. Dilatación sacular de la aorta ascendente con diámetro máximo de 6 cm. Placas de calcio en la raíz aórtica y aorta descendente. Corazón aumentado de tamaño a expensas principalmente del VI. Anillo de valvuloplastía mitral. Gruesas calcificaciones en la válvula aórtica. Pulmones bien insuflados, sin imágenes de condensación ni nódulos. No se observa derrame pleural. No se observa linfonodos hiliares o mediastínicos aumentados de tamaño. Suturas metálicas esternales. Quiste hepático.

Impresión:
Cardiomegalia. Valvulopatía aórtica. Leve dilatación fusiforme de aorta ascendente y dilatación sacular.